TOMOGRAFÍA COMPUTADA DE TÓRAX
HALLAZGOS: Las opacidades pulmonares permanecen sin variaciones al comparar con estudio anterior. Leve neumotorax derecho de menor cuantía que en el examen anterior. Tráquea y bronquios permeables y de calibre normal. Estructuras mediastínicas sin variaciones.